Hallazgos:
Examen técnicamente adecuado, con buena opacificación de la arteria pulmonar y sus ramas. Dudoso pequeño defectos de llene en rama para el segmento posterior del lóbulo superior derecho, con adecuada opacificación distal. Tronco de la arteria pulmonar de 30 mm de diámetro. Cámaras cardiacas de tamaño conservado, con relación VD/VI < 1. Grandes vasos mediastínicos sin alteraciones. Placas parietales mixtas en aorta. Dilatación de la arteria bronquial izquierda, mide 3 mm. No se observan linfonodos mediastínicos aumentados de tamaño. Superficies pleurales y pericardio sin alteraciones. Árbol traqueo-bronquial principal permeable. Extensos focos de condensación - atelectasia que compromete la totalidad de ambos lóbulos inferiores. Significativa disminución de la densidad y tamaño de las extensos focos de vidrio esmerilado de los lóbulos superiores y lóbulo medio. Aparición de nódulos centrolobulillares en el segmento posterior del lóbulo superior derecho y língula. Trazas de enfisema paraseptal de predominio en lóbulos superiores. Fracturas costales en el cuarto y quinto arcos costales anteriores derecho y en el quinto arco costal anterior izquierdo, no desplazadas. Tiroides aumentada de tamaño a expensas de múltiples lesiones hipodensas, sugerente bocio multinodular. Tubo traqueal con extremo distal a 38 mm de la carina. Sonda enteral con extremo distal infradiafragmático. Catéter venoso central yugular derecho con extremo distal de la vena cava superior.

Impresión diagnóstica:
Dudoso defecto de llene en rama para el segmento posterior de lóbulo superior derecho, que podría corresponder a un pequeño trombo pulmonar no oclusivo, sin signos de sobrecarga derecha. Condensación-atelectasia de ambos lóbulos inferiores. Aparición de nódulos centrolobulillares en el segmento posterior del lóbulo superior derecho y língula. Disminución del tamaño y densidad de los extensos focos de vidrio esmerilado de lóbulos superiores y medio. Trazas de enfisema centrolobulillar. Fracturas costales del cuarto y quinto arco costal derechos y del quinto arco costal izquierdo. Dilatación de la arteria bronquial izquierda. Resto del estudio sin cambios significativos.